TC de tórax
Descripción de hallazgos: Se evidencia una condensación parcial del lóbulo medio y completa del lóbulo inferior derecho, de aspecto atelectásico. Se observa otra condensación subsegmentaria basal posterior izquierda de aspecto atelectásico. En el segmento anterior del lóbulo superior derecho se evidencia un nódulo periférico de 6 mm de aspecto indeterminado. Se observan otros nódulos en el segmento apical del lóbulo superior derecho y el ápico posterior del lóbulo superior izquierdo, de hasta 3 mm calcificadoS, sin significado patológico. Existe moderado-severo derrame pleural a derecha, de predominio subpulmonar, asociado a engrosamiento nodular de la pleura en la porción superior y posterior del hemitórax y realce pleural tras la administración del contraste. Opacidades lineales en el segmento anterior del lóbulo superior derecho, de aspecto residual. No se observan signos de neumotórax. Grandes vasos mediastínicos de calibre y trayecto conservado. No se evidencian adenopatías mediastínicas. Cámaras cardíacas de adecuada amplitud.
Impresión diagnóstica: Moderado - severo derrame pleural derecho asociado a engrosamiento nodular de la pleura y realce de ésta, compatible con exudado. Considerar empiema pleural o derrame neoplásico. Atelectasia del lóbulo inferior derecho y parcial del lóbulo medio. Nódulo pulmonar del lóbulo superior derecho, de aspecto indeterminado.